Descripción de hallazgos:
Vía aérea principal permeable. Leve engrosamiento de las paredes bronquiales. Tenues y pequeñas opacidades en vidrio esmerilado peribroncovascular en segmento posterior del LSD no presentan variaciones significativas. No se identifica focos de condensación. Mínimo enfisema paraseptal y trazas de enfisema centrolobulillar sin variaciones. Nódulo subleural de 3 mm en el segmento medial del LM (imagen 214) sin cambios desde 2013, de evolución benigna. No se identifican nuevos nódulos. Superficies pleurales sin alteraciones. Grandes vasos mediastínicos permeables y de calibre normal. Reservorio de quimioterapia prepectoral derecho con extremo distal del catéter en AD. Corazón de tamaño normal, no se observa derrame pericárdico. No se observan adenopatías mediastínicas ni hiliares. Tampoco lesiones óseas de aspecto agresivo.

Impresión:
Tenues opacidades de aspecto inflamatorio del lóbulo superior derecho, sin variaciones respecto a estudio previo. Resto sin cambios significativos que consignar.